TOMOGRAFÍA COMPUTADA DE TÓRAX
DESCRIPCIÓN DE HALLAZGOS: Aorta ascendente, arco aórtico y aorta descendente de calibre conservado. La aorta descendente presenta curso tortuoso. Troncos arteriales supraaórticos permeables, de calibre normal. Las medidas de la aorta son las siguientes: · Plano valvular: 29 mm. · Porción sinusal: 47 mm. · Unión sino-tubular: 30 mm. · Aorta ascendente: 37 mm. · Arco aórtico transverso: 34 mm. · Aorta descendente proximal / media / distal: 33 / 32 / 32 mm. No se observan defectos de llene sugerentes de trombos, ni disección. Se identifica anillo de prótesis aórtica en tercio medio de aorta descendente. La prótesis de aorta descendente presenta una acodadura en su tercio medio-distal, sin determinar estenosis significativa, similar a control previo. En la cara posterior de este segmento se origina un bypass aorto-femoral común izquierdo que se encuentra permeable. Tronco de la arteria pulmonar de 29 mm de diámetro. Cámaras cardiacas de tamaño en límite superior, sin desviación del septo interventricular, con relación VD/VI menor a 1. Linfonodos mediastínicos de tamaño conservado. Pequeña hernia hiatal por deslizamiento. Árbol tráqueo-bronquial principal permeable. Pulmones bien insuflados, con banda atelectásica subsegmentaria en el LII. No se observa derrame pleural.
IMPRESIÓN: Control de disección aórtica operada sin evidencia de dilatación ni estenosis en aorta torácica. Prótesis aórtica permeable, sin signos de complicación. Bypass aorto-femoral común izquierdo permeable.